Informe de TC de tórax

Hallazgos:
Árbol traqueo bronquial principal permeable. No se observan imágenes de condensación ni nódulos pulmonares sospechosos. No se observa derrame pleural ni pericárdico. Corazón de tamaño normal. Grandes vasos mediastínicos de calibre y trayecto conservados. Linfonodos mediastínicos de tamaño normal. Persiste sin cambios significativos la configuración del tórax de tipo pectus excavatum. El tercio distal del esternón presenta incurvación hacia posterior, determinando menor diámetro anteroposterior e impronta la pared libre del ventrículo derecho. Índice de Haller de 3,2 y 2,3, medidos en inspiración y espiración respectivamente. Tilt esternal de 15°. No se observan lesiones óseas traumáticas ni destructivas en el esqueleto torácico.

Impresión:
Pectus excavatum, sin cambios con respecto a estudio previo.